TOMOGRAFÍA COMPUTADA DE TÓRAX

DESCRIPCIÓN DE HALLAZGOS:
Examen técnicamente adecuado, con buena opacificación de la arteria pulmonar y sus ramas. No se observan defectos de llene en el árbol arterial pulmonar compatibles con trombos. Tronco de la arteria pulmonar de 24 mm de diámetro. Cámaras cardiacas de tamaño conservado, con relación VD/VI < 1. Grandes vasos mediastínicos de calibre y trayecto conservados. Placas ateromatosas parcialmente calcificadas en el arco aórtico y en arteria subclavia izquierda. Árbol traqueo-bronquial principal permeable. Foco de condensación que compromete los segmentos basal posterior, basal lateral y parte del basal anteromedial del lóbulo inferior izquierdo. No se identifican nódulos de aspecto sospechoso. Opacidades atelectásicas en el aspecto posterior de ambos campos pulmonares. Mínima cantidad líquido pleural izquierdo. No se observa derrame pericárdico. Adenopatías para cardiaca anterior de 9 mm y subcarinal de 12 mm. Resto de los linfonodos mediastínicos de tamaño normal. Esqueleto torácico sin lesiones de aspecto destructivo. Fusión parcial de los arcos costales quinto al séptimo a izquierda, de aspecto constitucional. HALLAZGOS: Examen sin evidencia de tromboembolismo pulmonar. Foco de condensación en lóbulo inferior izquierdo. Mínimo derrame pleural a izquierda.